TC de tórax
Descripción de hallazgos: Traquea y bronquios permeables, de calibre normal. Enfisema pulmonar de predominio centro - lobulillar. Banda atelectásica subsegmentaria en el lóbulo medio. No se observan focos de condensación o nódulos sospechosos. No se observa derrame pleural. Grandes vasos del mediastino de trayecto y calibre conservado. Corazón de tamaño normal. Linfonodos hiliares y mediastínicos sin alteraciones. No se identifican lesiones óseas.
Impresión: Examen sin hallazgos sugerentes de diseminación secundaria en el tórax. Enfisema pulmonar.